Hallazgos: Árbol traqueo bronquial principal permeable, con calcificación de cartílagos traqueales. Pulmones adecuadamente insuflados, sin imágenes de condensación. Nódulo de 4 mm en lóbulo superior derecho (imagen 43) presente desde el año 2009. Pequeños granulomas calcificados. Quiste del espacio aéreo de 9 mm en el LSD. Superficies pleurales y pericardio sin alteraciones. Corazón de tamaño normal. Grandes vasos mediastínicos de trayecto y calibre normales. Leve elongación de tronco braquiocefálico derecho. Placas de calcio en la pared aórtica y en arterias coronarias. El tronco de la arteria pulmonar mide 28 mm y la aorta ascendente mide 32 mm. Cambios post.cirugía de revascularizació miocárdica. No se observan linfonodos mediastínicos mayores a 10 mm. Cambios degenerativos en columna de segmentos torácicos. Artrosis de articulaciones glenohumerales.
Impresión diagnóstica: Examen sin hallazgos sugerentes de diseminación de su enfermedad en el tórax.